Tomografía computada de tórax
Antecedentes: Lesión focal hepática. No se cuenta con exámenes previos.
Descripción de hallazgos: Vía aérea principal permeable, con algunas secreciones en la tráquea. No se observa focos de condensación. Leve enfisema pulmonar paraseptal. Enfermedad pulmonar difusa caracterizada por opacidades reticulares y en vidrio esmerilado de predominio periférico, algo mayores en las bases, asociadas a algunas bronquiolectasias por tracción y bandas parenquimatosas. No se observa panal. No se identifica nódulos pulmonares de morfología sospechosa. Pequeños nódulos calcificados periféricos pulmonares bilaterales, benignos. No se observa derrame pleural. Glándula tiroides aumentada de tamaño de forma difusa, con pequeños nódulos. Grandes vasos mediastínicos permeables, con placas de ateroma parcialmente calcificadas en aorta descendente. Troncos supraaórticos elongados. La raíz aórtica impresiona algo dilatada en este estudio no gatillado. No se observa adenopatías. Corazón de tamaño normal. Calcificación del anillo mitral y de las arterias coronarias. Esqueleto torácico sin lesiones infiltrativas. Secuelas de fracturas costales posteriores derechas.
Impresión diagnóstica: Sin evidencias de diseminación torácica. Enfermedad pulmonar difusa con algunos elementos de fibrosis, con patrón de probable UIP. Enfisema pulmonar. Ateromatosis aortocoronaria. Dilatación de la raíz aórtica. Bocio.